HALLAZGOS:
Árbol tráqueo-bronquial principal permeable. No se observan imágenes de condensación. Engrosamiento septal interlobulillar liso difuso, más marcado en la periferia y ambas bases, asociado a discreto vidrio esmerilado bibasal. Nódulo en vidrio esmerilado de 6 mm en el segmento apical del lóbulo superior derecho (imagen 107). Leve derrame pleural derecho, con componente cisural. Corazón aumentado de tamaño a expensas de la aurícula izquierdo. Grandes vasos mediastínicos de trayecto y calibre normales. Ateromatosis cálcica aortocoronaria y de vasos supraaórticos. Calcificaciones en el plano valvular aórtico Adenopatía subaórtica de 12 mm. Esqueleto torácico sin lesiones de carácter agresivo.

IMPRESIÓN:
Signos de congestión pulmonar. Derrame pleural derecho leve. Leve esclerosis calcificada de la válvula aórtica. Pequeño nódulo pulmonar subsólido del LSD de naturaleza indeterminada.